Hallazgos:
Arbol traqueobronquial principal permeable. No observo focos de condensación ni nódulos pulmonares. Pequeña banda atelectásica basal derecha Mínimo enfisema centroacinar del lóbulo superior derecho. Tenues opacidades reticulares subpleurales bibasales, de aspecto inespecífico. No observo derrame pleural. Corazón de tamaño normal. Grandes vasos mediastíicos de calibre y trayecto conservados. Placas de ateromas calcificadas aorticas. No observo lifonodos mediastínicos aumentados de tamaño. Esqueleto torácico sin lesiones infitrativas ni traumáticas evidentes.

Impresión diagnóstica:
Mínimo enfisema plulmonar.